HALLAZGOS: Se observa un área de estenosis del istmo de la aorta a 2,7 cm distal al origen de la arteria sublavia izquierda, con un lumen de 3 mm. La coartación se extiende por 2 mm. Colaterales dependientes de la arteria subclavia derecha e izquierda, entre ambas arterias mamarias internas y primeras intercostales. Hay colaterales mas finas en situación paravertebral La aorta post estenosis presenta un leve aumento de su calibre hasta 2.8 cm. El calibre en la unión toracoabdominal es de 15 mm. Placa ateromatosa blanda de 3 mm. de espesor, de superficie irregular, previa a la coartación. No se observa otras placas ateromatosas aorticas. Arteria pulmonar permeable, al igual que sus ramas principales y segmentarias. El tronco de la arteria pulmonar mide 28 mm. de diámetro. Corazón aumentado de tamaño, hipertrofia del ventrículo izquierdo, con engrosamiento concéntrico de sus paredes, mide 14 mm. a nivel del septum. No se observa adenopatías mediastínicas. Tráquea y bronquios principales permeables. No se observan focos de condensación pulmonar. Tenues fenómenos hipoventilatorios en segmentos basales posteriores y apicales del lóbulos inferiores. No se observa neumotórax ni derrame pleural.
IMPRESIÓN: Coartación aórtica a nivel del istmo, colaterales mamarias internas, intercostales y paravertebrales. Hipertrofia ventricular izquierda.